Informe de TC de tórax
Hallazgos: Vía aérea principal permeable. Persiste imagen nodular sólida en la pared lateral derecha de la tráquea, a aproximadamente 15 mm de la carina, cuyo componente hacia el mediastino persiste sin variaciones significativas de tamaño, mide 18 x 7 mm, sin embargo ha disminuido el componente nodular endoluminal. No se observa focos de condensación. Mínimo enfisema paraseptal apical derecho. Persiste nódulo alargado en el segmento lateral del lóbulo medio de 6 mm, sin variaciones significativas de tamaño (imagen 91). Dos nódulos sólidos en los segmentos basal anterior del lóbulo inferior derecho y basal lateral del lóbulo inferior izquierdo, que han aumentado discretamente de tamaño, de 6 a 7 mm. Pequeñas densidades nodulares en el segmento basal lateral del lóbulo inferior izquierdo, sin cambios. No se observa derrame pleural. La aorta ascendente mide 41 mm y el tronco de la arteria pulmonar 31 mm, se encuentran permeables. Corazón de tamaño conservado. Linfonodos mediastínicos paratraqueales inferiores derechos de hasta 9 mm e hiliares derechos de 7 mm. Nódulo tiroídeo ísmico de 14 mm, sin cambios. Esqueleto torácico sin lesiones destructivas. Pequeña hernia diafragmática posterior izquierda con contenido adiposo.
Impresión: Nódulo sólido parietal traqueal derecho según lo descrito, con disminución de tamaño en su componente endoluminal y estabilidad de tamaño del componente parietal. Nódulos pulmonares bilaterales, dos de ellos de leve mayor tamaño. Dilatación de aorta ascendente y del tronco de la arteria pulmonar. Nódulo tiroídeo ístmico.